Hallazgos: Examen técnicamente adecuado, con buena opacificación de la arteria pulmonar y sus ramas. No se observan defectos de llene en el árbol arterial pulmonar compatibles con trombos. Tronco de la arteria pulmonar de 28 mm de diámetro. Cámaras cardiacas de tamaño conservado, con relación VD/VI < 1. No se identifica derrame pericárdico. Grandes vasos mediastínicos de trayecto y calibre normales. No se observan linfonodos mediastínicos mayores de 10 mm. No se identifica derrame pleural ni neumotórax. Árbol traqueo-bronquial principal permeable. Pulmones adecuadamente insuflados, sin nódulos sospechosos evidentes. Múltiples opacidades parcheadas en vidrio esmerilado y pequeños focos de condensación que comprometen todos los segmento pulmonares, de distribución peribroncovascular y periférica, de predominio en porciones declives. Esqueleto torácico sin lesiones traumáticas ni infiltrativas evidentes.
Impresión: Examen sin evidencias de tromboembolismo pulmonar. Hallazgos tomográficos altamente sugerentes de neumonía por COVID-19.